Hallazgos: Árbol traqueo-bronquial principal permeable. Derrame pleural derecho de moderada cuantía, de aspecto loculado, con distribución hacia los segmentos posteriores y anterosuperiores del hemitórax derecho, con engrosamiento y realce pleural hacia la región apical y basal, y múltiples nódulos, el mayor basal posteroinferior. Cambios postquirúrgicos de aparente segmentectomía superior del LID, con elementos densos de sutura. Masa con densidad de partes blandas de centro hipodenso del lóbulo inferior derecho, que mide 34 x 40 mm, asociado a distorsión del parénquima pulmonar adyacente, con imágenes de relleno alveolar y vidrio esmerilado periféricas. Pequeño nódulo calcificado de 3 mm en el segmento anterior del LSI de aspecto benigno. Extenso enfisema pulmonar paraseptal y centrolobulillar bilateral de predominio hacia los segmentos superiores. Foco de relleno alveolar del segmento posterior del lóbulo superior derecho. Corazón de tamaño normal. No se observa derrame pericárdico. Grandes vasos mediastínicos de trayecto y calibre normales. Ateromatosis calcificada de la aorta y sus ramas coronarias. Linfonodos hiliares derechos y subcarinales aumentados de tamaño, este ultimo de hasta 15 mm en su eje menor. Lesión esclerótica del 6° arco costal posterior derecho de 26 mm de longitud. Fractura antigual del octavo arco posterior derecho.
Impresión: Masa pulmonar derecha necrótica de aspecto neoplásico, asociado a derrame pleural derecho ipsilateral loculado, con nódulos compatible con implantes. Lesión esclerótica costal derecha, posiblemente un implante secundario. Foco de condenación del segmento posterior del LSD. Puede ser de origen inflamatorio - infeccioso. Enfisema pulmonar bilateral severo. Adenopatías hiliares y mediastínicas, inespecíficas. Ateromatosis calcificada aortocoronaria